Informe de TC de tórax

Hallazgos:
Pectus excavatum operado (2013). Dolor torácico. Hallazgos. No se observa neumotórax ni derrame pleural. No se observa foco de condensación. Estructuras vasculares mediastínicas de trayecto y calibre normales. Cámaras cardíacas de tamaño normal. Cambios postquirúrgicos en arcos costales anteriores . A derecha, algunos improntan la superficie pleural y el parénquima pulmonar adyacente generando pequeñas bandas atelectásicas. En el parénquima pulmonar del LM, adyacente al 5° arco costal anterior se observa además discreta dilatación de estructuras vasculares arteriales y venosas y aparente comunicación con ramas de la arteria mamaria interna, también dilatada, no pudiendo descartar pequeña fístula sistémico-pulmonar a ese nivel. Pequeña exostosis interna en el quinto arco costal anterior derecho, tipo costilla intratorácica tipo II.

Impresión:
Cambios postquirúrgicos de pectus excavatum. Costilla intratorácica tipo II en relación al quinto arco costal anterior derecho. Imágenes sugerentes de fístula sistémico-pumonar en LM